HALLAZGOS: La masa del lóbulo superior izquierdo ha aumentado significativamente de tamaño, mide 11 cm aproximadamente en el eje mayor y ha invadido completamente el mediastino, rodeando e infiltrando la traquea distal e incluso parte del bronquio fuente derecho, los cuales se observan disminuidos de calibre. El bronquio fuente izquierdo y el bronquio del lobulo superior izquierdo también se observan rodeados e infiltrados por la masa, con importante disminución de su calibre. La traquea a nivel de la carina presenta un calibre de aproximadamente 5 mm La arteria pulmonar izquierda se observa prácticamente amputada, con lumen filiforme. Signos sugerentes de linfangitis carcinomatosa en el lóbulo superior e inferior izquierdo que no estaban presentes en control previo. Pequeño defecto de llene sospechoso de trombo en la rama arterial para el segmento basal lateral y posterior del lobulo inferior derecho. Vena cava permeable. Pequeño defecto de llene en la orejuela auricular izquierda, que puede corresponder a trombo o infiltración tumoral. No se observa lesiones óseas,
IMPRESIÓN: Ca pulmonar izquierdo, con importante crecimiento de la masa tumoral e invasión del mediastino. Signos de linfangitis carcinomatosa en el pulmón izquierdo. Imagen sospechosa de trombo en rama arterial segmentaria del lobulo inferior derecho. Probable trombo o infiltración tumoral en aurícula izquierda.